Hallazgos:
Arbol traqueobronquial principal permeable. Grandes vasos mediastínicos de calibre y trayecto habituales. Leve enfisema pulmonar centrolobulillar en ambos lóbulos superiores. Tenue opacidad nodular mal definida en vidrio esmerilado de 4 mm, en el segmento apical de LSD (imagen 74). Pequeños nódulos calcificados de 3 mm en el segmento apicoposterior del LSI (imagen 130) y basal superior del LII (imagen 129). No se observan focos de condensación. No se identifican adenopatías mediastínicas. No se identifica derrame pleural ni pericárdico. Corazón de tamaño normal. Ateromatosis calcificada aórtica, en la arteria coronaria izquierda, el origen del tronco arterial braquiocefálico y de la carótida interna izquierda. No se observan lesiones óseas torácicas traumáticas o destructivas.

Impresión:
Sin evidencias de diseminación torácica. Pequeña opacidad nodular en vidrio esmerilado en el LSD, indeterminada, se sugiere controlar. Leve enfisema pulmonar Ateromatosis calcificada aórtica.